Hallazgos:
Árbol tráqueo-bronquial principal permeable. No se observa imágenes de condensación. Opacidades reticulares comprometiendo aspecto periférico de ambos lóbulos inferiores, asociado a bronquiectasias por tracción y vidrio esmerilado en estas mismas zonas. Las alteraciones tienen predominio basal. Aorta torácica de calibre conservado. El tronco de la arteria pulmonar mide 30 mm. No se observa derrame pleural. No se observa linfonodos mediastínicos aumentados de tamaño. Corazón de tamaño normal. Hernia hiatal por deslizamiento.

Impresión:
Enfermedad pulmonar intersticial fibrosa secundaria a colagenopatía. El patrón en este control es sugerente de NSIP. Leve aumento de calibre del tronco de la arteria pulmonar.